Tomografía computada de tórax
Hallazgos: Arbol tráqueo bronquial principal permeable. Hay múltiples opacidades pulmonares de relleno alveolar comprometiendo ambos lóbulos inferiores, hay un foco más pequeño en el segmento lingular superior. Derrame pleural laminar a derecha. En el mediastino no se demuestra adenopatía existiendo múltiples linfonodos algunos de ellos calcificados en ubicación paratraqueal inferior. Sonda enteral por esófago torácico con extremo distal a nivel del estómago. La aorta y la arteria pulmonar de calibre normal. Se demuestra adecuada permeabilidad de tronco y ramas principales de la arteria pulmonar.
Impresión diagnóstica: Múltiples focos de relleno alveolar bilaterales, planteado como primera posibilidad una neumonía multifocal. Derrame pleural derecho de leve cuantía.